Descripción de hallazgos: Pulmones hipoinsuflados. Tráquea y bronquios principales permeables y de calibre normal. En la cisura menor se observa una opacidad nodular de 6 mm y en la periferia a esta misma altura un pequeño nódulo de 5 mm. Nódulo de 7 mm en segmento lateral del lóbulo medio, adyacente a la superficie diafragmática. Nódulos pulmonares en el segmento lateral del lóbulo inferior izquierdo de 6 y 7 mm de diámetro respectivamente. Nódulo de 9 mm en la cisura mayor a izquierda. Opacidades de aspecto hipoventilatorio basal bilateral. No se observan focos de condensación sugerentes de neumonia. No se observa derrame pleural. Banda atelectásica en el lóbulo inferior izquierdo. Grandes vasos de configuración y calibre conservado. Ateromatosis nórtica y de arterias coronarias. Aumento del diámetro de la arteria pulmonar (3.5 cm). En el mediastino se observan numerosos linfonodos todos ellos menores de 10 mm y también se aprecian linfonodos en las regiones hiliares. En ambas regiones axilares se observan numerosos linfonodos, el mayor de ellos de 1.9 cm a derecha. No se identifica lesiones óseas. Espondilosis dorsal. Glándulas suprarrenales normales. Formación nodular parcialmente calcificada en el lóbulo hepático derecho de 3.2 cm.
Impresión: Pequeños nódulos pulmonares que pueden corresponder a linfonodos, dado que algunos de ellos se ubican en la proyección de la cisura o la superficie pleural. Adenopatías axilares y múltiples pequeños linfonodos mediastínicos. Aumento de calibre de la arteria pulmonar que sugiere una hipertensión pulmonar. Ateromatosis aórtica.